TC de tórax
Antecedentes clínicos: Obs tromboembolismo pulmonar. Obs síndrome aórtico agudo.
Descripción de hallazgos: Artefactos de movimiento que limitan la evaluación de la circulación pulmonar en el nivel subsegmentario. En éstas condiciones no se observan defectos de llene que sugieran trombos. El tronco de la arteria pulmonar mide 23 mm. Corazón de tamaño normal sin signos sobrecarga derecha. Aorta torácica de trayecto y calibre conservado, sin evidencia de hematoma intramural, disección úlcera penetrante. Vía venosa en vena cava superior. Linfonodos mediastínicos e hiliares de tamaño normal. Tráquea y bronquios permeables. Focos de condensación periféricos en ambos lóbulos inferiores, rodeados de vidrio esmerilado, sin imágenes de excavación, algunos de ellos con disposición que sugiere un patrón perilobulillar. No se observan signos inflamatorios de la vía aérea distal. No se observa derrame pleural. Estructura ósea sin lesiones. Riñones de mayor volumen que lo habitual.
Impresión: Examen sin hallazgos sugerentes de tromboembolismo pulmonar o de enfermedad aórtica aguda. Focos de condensación bibasales que podrían corresponder a un compromiso infeccioso o neumonía organizada.